Tomografía computada de tórax

Hallazgos:
Tráquea y bronquios principales permeables. Bandas atelectásicas basales y en língula. Parénquima pulmonar sin imágenes de condensación ni nódulos sospechosos. Nódulo solido de 3 mm en el segmento basal lateral del LID (Imagen 190), sin cambios. Nódulo benigno calcificado en el segmento basal posterior del LII (Imagen 181). Corazón de tamaño normal. Calcificaciones de la válvula pulmonar y mitral. Arterias coronarias con calcificaciones parietales. Derrame pericárdico leve. Grandes vasos mediastínicos de trayecto y calibre conservado. Placas ateromatosas calcificadas en arco aórtico, aorta descendente, vasos supraaórticos. No se observan adenopatías hiliares, mediastínicas ni procesos expansivos mediastínicos. No se aprecia lesiones óseas traumáticas ni destructivas.

Impresión diagnóstica:
Nódulo pulmonar benigno. Ateromatosis aortocoronaria.